Hallazgos:
Árbol tráqueo-bronquial principal permeable. Se aprecia progresión de la enfermedad metastásica, caracterizada por aumento de tamaño y densidad de los nódulos pulmonares previamente descritos. Por ejemplo, el nódulo ubicado en el segmento basal anterior del LID, mide 7,5 mm (imagen 197) y previamente 5 mm (imagen 194) y un nódulo ubicado en el segmento basal posterior del lóbulo inferior izquierdo (imagen 261) mide 7 mm y medía 4 mm. No se observa imágenes de condensación, derrame pleural ni neumotórax. Corazón de tamaño normal. Pericardio sin alteraciones. Grandes vasos mediastínicos de trayecto y calibre normal. No se observa linfonodos mediastínicos aumentados de tamaño. Esqueleto sin lesiones infiltrativas. Leve irregularidad de la cortical interna de arcos costales anteriores y superiores derechos, inespecífica. Reservorio de quimioterapia en región pectoral derecha con catéter con extremo distal en aurícula derecha.

Impresión diagnóstica:
Aumento de tamaño de los nódulos pulmonares, compatible con progresión de la enfermedad.